Tomografía computada de tórax
Hallazgos: Árbol traqueobronquial principal permeable. Bronquios de calibre normal. Pulmones adecuadamente insuflados, sin focos de condensación ni opacidades en vidrio esmerilado significativas. Dos pequeños nódulos sólidos con centro radiolúcido de 4 mm en segmento posterior del lóbulo superior derecho y otro en el segmento anterior del lóbulo superior izquierdo (imágenes 198 y 130 respectivamente). Un tercer pequeño nódulo de 3 mm en segmento superior del lóbulo inferior derecho. Nódulo de 4mm adosado a la cisura menor, con aspecto de linfonodo intrapulmonar. Corazón de tamaño normal. Pericardio fino, sin derrame. Superficies pleurales sin alteraciones. Grandes vasos mediastínicos de trayecto y calibre conservado. Linfonodos mediastínicos menores de 10 mm. Esqueleto torácico sin lesiones agresivas.
Impresión: Estudio sin hallazgos de neumonía multifocal. Dos pequeños nódulos pulmonares con centro radiolúcido, de naturaleza indeterminada. Considerar controlar entre 6 a 8 semanas.